Hallazgos: Ha disminuido significativamente el compromiso pulmonar descrito previamente, actualmente corresponde a opacidades en vidrio esmerilado, mayor a derecha y mínimo engrosamiento septal. No se han agregado focos de condensación, derrame pleural ni neumotórax. Tampoco se observan nódulos sospechosos. Vía aérea principal permeable. Grandes vasos mediastínicos permeables y calibre normal, con algunas placas ateromatosas en aorta. Reservorio de quimioterapia pectoral derecho con extremo distal de catéter en vena cava superior. Corazón de tamaño normal, no se observa derrame pericárdico. Han remitido las adenopatías y los cambios inflamatorios del tejido adiposo axilar izquierdo. Leve acuñamiento de T11.